Informe de TC de tórax
Antecedentes clínicos: Seguimiento de nódulos pulmonares.
Hallazgos: Tráquea y bronquios permeables, de calibre conservado. Leve engrosamiento bronquial bilateral. Persisten pequeñas imágenes nodulares en la regiones superiores, de hasta 3 mm. sin variaciones. Nódulo en el lóbulo medio de 5 mm (imagen 83). No se observan focos de condensación. Superficies pleurales normales. Aorta torácica de trayecto y calibre conservado, con placas cálcicas la pared del cayado. Tronco de la arteria pulmonar de calibre normal. Corazón de tamaño normal. No se observan linfonodos mediastínicos o hiliares aumentados de tamaño. Cambios degenerativos de columna dorsal.
Impresión: Pequeñas imágenes nodulares pulmonares, sin cambios. Nódulo pulmonar en lóbulo medio estable.